Antecedentes clínicos de disección aórtica. Se dispone solo de tomografía computada del 2011 para comparar. Hallazgos. Cambios postquirúrgicos de reemplazo aórtico ascendente, en cayado aórtico y prótesis subclavia izquierda. Flap de disección residual desde el arco distal hacia la aorta descendente, con lumen falso permeable, de mayor calibre que el lumen verdadero y mayor que en examen previo y áreas de trombosis parcial del lumen verdadero en la aorta descendente, a la altura de la vena pulmonar inferior izquierda, no visible en estudio previo. El máximo diámetro de la aorta torácica a nivel descendente proximal en 71 mm (versus 64 mm en examen previo). Tronco braquiocefálico de calibre normal. Se ha agregado estenosis obstructiva en origen de AC común izquierda con material hipodenso adyacente a área de sutura. Se observa además importante estenosis obstructiva con material hipodenso, próximal a la prótesis subclavia, la que se encuentra permeable. Ateromatosis moderada y elongación aórtica descendente, sin cambios. Las medidas de la aorta son las siguientes: Plano valvular 26 x 26 mm. Región sinusal 41 x 41 x 45 mm. Aorta ascendente de 45 x 42mm, sin variación. Pliegue aórtico ascendente. Arco aórtico de 34 x 27 mm. Aorta descendente proximal de 74 x 60 mm, con lumen verdadero 9 mm. Mide previamente de 63 x 57 mm y lumen verdadero de 11 mm. Aorta supradiafragmática de 59 x 53 mm, con importante elongación, con lumen verdadero de 8 mm. Arteria pulmonar de calibre normal, de 28 mm, permeable. Corazón de tamaño normal. No se observa derrame pericárdico. Ausencia de vena innominada, subclavia y yugular izquierdas en lecho quirúrgico. Vía Aérea principal permeable. Secreciones traqueales. Bula subpleural en lóbulo inferior derecho de 23 mm. No se identifica áreas de condensación ni nódulos sospechosos. No se observa derrame pleural. Esternotomía con alambres de cerclaje continuos. Cambios degenerativos de la columna dorsal. No se identifican adenopatías. Tiroides multinodular, aumentada de tamaño. Clips metálicos en el mediastino y las partes blandas de la región pectoral derecha.

Impresión:
Disección residual en aorta descendente, con lumen falso permeable y trombosis parcial del lumen verdadero y mayor dilatación respecto del control del 2011. Estenosis obstructiva en origen de AC común y de la arteria subclavia izquierda. Resto sin variaciones significativas.